Tomografía computada de tórax

Descripción de hallazgos:
Árbol tráqueo-bronquial principal permeable. Grandes vasos mediastínicos de trayecto y calibre normal. Pulmones bien insuflados, sin imágenes de condensación. Opacidad nodular en vidrio esmerilado de 6 mm. en segmento apico posterior del lóbulo superior izquierdo. No se observa derrame pleural. No se observa linfonodos mediastínicos aumentados de tamaño. Corazón de tamaño normal. Bocio difuso. Vía venosa central con su extremo distal en vena cava superior.

Impresión diagnóstica:
Opacidad nodular en vidrio esmerilado en el lóbulo superior izquierdo, de naturaleza indeterminada. Bocio difuso.